Tomografía computada de tórax
Descripción de hallazgos: Vía aérea principal permeable. Pulmones adecuadamente insuflados, sin imágenes de condensación. Nódulos pulmonares bilaterales, algunos a derecha parcialmente calcificados, sin cambios respecto a exámenes previos disponibles. No han aparecido nuevos nódulos. Superficies pleurales y pericardio sin alteraciones. Corazón de tamaño normal. Grandes vasos mediastínicos de trayecto y calibre normales. Esqueleto torácico sin lesiones de aspecto agresivo. Hemangioma en vértebras T6 y T10. Nódulo tiroideo derecho hipodenso de 6 mm de diámetro.
Impresión: Control de nódulos pulmonares bilaterales, sin cambios respecto a estudio previos disponibles, con estabilidad mayor a 3 años (control del 2013). Nódulo tiroideo derecho.